TC de tórax

Hallazgos:
Tráquea y bronquios permeables y de calibre normal. No se observan focos de condensación ni nódulos pulmonares. Superficies pleurales normales. Grandes vasos de configuración y calibre normal. Corazón de tamaño normal. Linfonodos mediastínicos sin alteración.

Impresión:
Examen sin hallazgos patológicos.